Descripción de hallazgos:
Vía aérea central permeable. Pulmones adecuadamente insuflados, sin focos de condensación. Cicatriz parenquimatosa en el segmento posterior del LSD. Finas opacidades atelectásicas-cicatriciales izquierdas. Nódulo subsólido de 6 mm en segmento apicoposterior del lóbulo superior izquierdo (im 73). Nódulos calcificados de 3 mm en ambos lóbulos superiores e inferior izquierdo. Otrás dos imágenes pseudonodulares en segmento superior del lóbulo inferior izquierdo, posiblemente impactación mucosa. Placas pleurales calcificadas y parcialmente calcificadas izquierdas adyacentes al segmento superior y basal lateral del lóbulo inferior y apicoposterior del lóbulo superior . No identifico derrame pleural. Corazón de tamaño normal. Sin derrame pericárdico. Grandes vasos mediastínicos de trayecto y calibre normales. Ateromatosis calcificada aortocoronaria. No identifico adenopatías medistínicas ni axilares. Linfonodo hiliar derecho calcificado de 4 mm. No observo lesiones óseas destructivas. Cicatrices renales bilaterales.

Impresión:
Sin evidencias de diseminación torácica. Pequeña opacidad nódular subsólida de 6 mm. en lóbulo superior izquierdo, inespecífica. Cicatriz parenquimatosa en el LSD. Placas pleurales izquierdas calcificadas de aspecto secuelar. Ateromatosis aortocoronaria.